TC DE TÓRAX
DESCRIPCIÓN DE HALLAZGOS: Gran masa sólida que ocupa casi la totalidad del hemitórax izquierdo y se extiende a la pared torácica y al retroperitoneo de ese mismo lado, de aspecto lobulado, heterogéneo, con áreas hipodensas que pudiesen corresponder a necrosis, trayectos vasculares finos y calcificaciones, que desplaza todas las estructuras mediastínicas hacia contralateral. Existe una pequeña cantidad de parénquima pulmonar izquierdo en su espesor hacia el vértice. Tráquea y árbol bronquial principal derecho permeable. El bronquio fuente izquierdo se encuentra permeable en su origen, disminuyendo progresivamente de calibre a medida que se interna en el espesor de la masa. Leve cantidad de derrame pleural izquierdo. Aorta torácica, arteria pulmonar, origen de los troncos supraaórticos y vena cava superior permeables. La VCS está disminuida de calibre. No hay representación de la vena pulmonar inferior izquierda, lo que impresiona por compromiso tumoral. Se logra identificar algunas adenopatías preaórticas, paracardiacas y supraclaviculares izquierdas. Corazón desplazado hacia la derecha, es de tamaño conservado. Leve derrame pericárdico. Prominencia de los vasos del tejido celular subcutáneo de la pared torácica anterior a izquierda, asociados a edema del tejido subcutáneo.
IMPRESIÓN: Masa sólida en hemitórax izquierdo, según lo descrito. Considerar dentro de los diagnósticos diferenciales un origen neuroectodérmico v/s sarcomatoso; a pesar de la edad, no podemos descartar un blastoma pleuropulmonar.